Antecedentes clínicos:
Neumonía.

Hallazgos:
Vía aérea principal permeable. Extenso foco de condensación del lóbulo superior izquierdo, con broncograma aéreo y vidrio esmerilado, que compromete los segmentos ápicoposterior y língula. Fino retículo periférico en los lóbulos inferiores, asociado a escasas bronquiolectasias por tracción y vidrio esmerilado. No se observa panalización. No se identifica nódulos pulmonares sospechosos. Mínimo enfisema pulmonar paraseptal. Derrame pleural laminar izquierdo. Grandes vasos del mediastino de calibre conservado, con extensas placas de ateroma calcificadas parietales aórticas. Corazón de tamaño normal. Calcificaciones en arterias coronarias. No se observa derrame pericárdico. Linfonodos mediastínicos paratraqueales inferiores izquierdos e hiliares izquierdos levemente aumentados de tamaño hasta 11 mm. Pequeño nódulo de estirpe lipomatosa en los músculos subescapulares derechos, posiblemente lipoma. Fracturas costales derechas con signos de consolidación en evolución. No se observa lesiones infiltrativas en el esqueleto torácico. Pequeña hernia hiatal por deslizamiento. Pequeño nódulo hipodenso hepático derecho de aspecto quístico.

Impresión:
Extensa neumonía del lóbulo superior izquierdo. Signos de enfermedad pulmonar intersticial inicial. Derrame pleural laminar izquierdo. Pequeñas adenopatías mediastínicas e hiliares izquierdas. Ateromatosis aortocoronaria. Hernia hiatal.